TOMOGRAFÍA COMPUTADA DE TÓRAX

DESCRIPCIÓN DE HALLAZGOS:
Examen técnicamente adecuado, con buena opacificación de la arteria pulmonar y sus ramas. La rama derecha de la arteria pulmonar presenta un extenso trombo adosado a la pared y con calcificación en su espesor, que se extiende hacia la rama intermedia y luego hacia los segmentos basales posterior y medial del lóbulo inferior derecho, no identificando flujo de contraste hacia estos segmentos. Las arterias para lóbulo medio y segmento superior del lóbulo inferior derecho se observan disminuidos de calibre. La arteria del segmento basal lateral si bien muestra adecuado flujo, se observa de aspecto tortuoso. En campo pulmonar derecho no se identifican defectos de llene en abruptos que sugieran la presencia de trombos agudos, sin embargo se aprecia disminución progresiva de la representación arterial hacia los segmentos basales posterior y lateral, que puede estar determinado por artefacto de flujo o finos trombos. Tronco de la arteria pulmonar dilatado, mide 39 mm de diámetro. Crecimiento de cavidades derechas y signos de hipertrofia del VD. La pared ventricular derecha alcanza un grosor de 6 mm. Relación VD/VI mayor a 1. Aorta torácica de calibre normal, con algunas calcificaciones en el arco. Adenopatías mediastínicas paratraqueales derechas, sin cambios. Superficies pleurales y pericardio sin alteraciones. El patrón intersticial fibrosante caracterizado por retículo intralobulillar y engrosamiento septal con compromiso predominante en lóbulos inferiores, asociado a bronquiectasias-bronquiolectasias por tracción y panalización exuberante no han variado significativamente. Esqueleto óseo torácico sin lesiones agresivas. Marcada dilatación esofágica sin cambios.

IMPRESIÓN:
Tromboembolismo pulmonar crónico según lo descrito, asociado a signos de hipertensión pulmonar y dilatación de cavidades cardíacas derechas. Hipertrofia ventricular derecha. Enfermedad pulmonar difusa fibrosante, secundaria a colagenopatía, sin cambios significativos.